Informe de TC de tórax

Hallazgos:
Árbol traqueo-bronquial principal permeable. Bronquiolectasias cilíndricas en los lóbulos inferiores. No se observa imágenes de condensación. Pequeño nódulo peribronquiolar de 4 mm en el lóbulo superior derecho (imagen 65), sin cambios significativos. No se observa otros nódulos Superficies pleurales y pericardio sin alteraciones. Corazón de tamaño normal. Grandes vasos mediastínicos de calibre normal. Ateromatosis calcificada aórtica. No se observa linfonodos mediastínicos mayores de 10 mm. Linfonodo parcialmente calcificado paratraqueal derecho bajo. Esqueleto torácico sin lesiones infiltrativas. Cambios degenerativos de la columna dorsal. Reservorio de quimioterapia parcialmente visualizado en región pectoral izquierda, con catéter con extremo distal hacia cefálico en vena yugular interna izquierda.

Impresión:
Pequeño nódulo pulmonar del lóbulo superior derecho, sin cambios significativos. Ateromatosis aórtica.